Tomografía computada de tórax
Hallazgos: Arbol tráqueo bronquial principal permeable. Ascenso del hemidiafragma derecho. Atelectasia pasiva en el lóbulo medio. Bandas atelectásicas subsegmentarias basales bilaterales. No se observa nódulos pulmonares sospechosos. Superficies pleurales y pericardio sin alteraciones. Corazón de tamaño normal. Ateromatosis cálcica de aorta, tronco supraaórticos y coronarias. El resto de los grandes vasos mediastínicos son de calibre y trayecto conservados. No se observan linfonodos mediastínicos aumentados de tamaño. Masa de partes blandas adyacentes a la segunda costilla de 21 mm. en la porción más proximal en la unión condro-esternal y en la región del manubrio esternal. Numerosas lesiones osteolíticas en esqueleto torácico y fracturas.
Impresión: Atelectasias basales Ateromatosis cálcica aorto-coronaria. Numerosas lesiones osteolíticas, fracturas y masa de partes blandas en esqueleto torácico concordantes con el antecedente de mieloma.